Informe de TC de tórax
Hallazgos: Árbol tráqueo-bronquial principal permeable. Grandes vasos mediastínicos de trayecto y calibre normal. Pulmones bien insuflados, sin imágenes de condensación ni nódulos. No se observa derrame pleural. No se observa linfonodos mediastínicos aumentados de tamaño. Corazón de tamaño normal. En arcos posteriores de las costillas 9, 10 y 11 derechas, se observan fracturas no desplazadas con formación de callo óseo exuberante.
Impresión: Fracturas de costillas 9, 10 y 11 derechas no desplazadas, en resolución.